Informe de TC de tórax

Hallazgos:
Vía aérea principal permeable. Arquitectura pulmonar conservada. No se observa imágenes de condensación ni nódulos sospechosos. Superficies pleurales y pericardio sin alteraciones. Grandes vasos mediastínicos y supraaórticos de calibre y trayecto conservado. Corazón de tamaño normal. Linfonodos cervicales inferiores, mayor a izquierda, prevasculares, paratraqueales superiores e inferiores bilaterales, paraaórticos, subcarinales, paracardiacos, hiliares bilaterales y retrocrurales aumentados de tamaño, alcanzando hasta 14 mm a nivel cervical inferior izquierdo. No se observa derrame pleural. Esqueleto torácico sin lesiones de aspecto agresivo. Múltiples adenopatías en el ligamento gastro-hepático, mesenterio y retroperitoneo, dispuestos en conglomerados de hasta 44 mm.

Impresión diagnóstica:
Adenopatías cervicales inferiores, mediastínicas y abdominales, compatibles con diagnóstico de referencia.